TC DE TÓRAX

ANTECEDENTES:
CA de colon metastásico. Búsqueda de foco infeccioso. Se compara con tomografía del 18 de diciembre de 2017

HALLAZGOS:
Tráquea y bronquios permeables. Numerosos nódulos pulmonares bilaterales de mayor tamaño en el estudio previo, el mayor de ellos de 27 mm en el lóbulo superior izquierdo (medía 22 mm). Bandas atelectásicas subsegmentarias basales derechas. No se observan focos de condensación. No se observa derrame pleural. Catéter venoso en aurícula derecha. Aorta torácica y arteria pulmonar de calibre conservado. Corazón de tamaño normal. No se observan adenopatías mediastínicas o hiliares. Linfonodos cervicales inferiores y axilares normales. Estructura ósea sin lesiones destructivas o infiltrativas.

IMPRESIÓN:
Sin hallazgos sugerentes de un compromiso infeccioso en el tórax. Bandas atelectásicas basales derechas. Aumento significativo de de tamaño de nódulos pulmonares.